Tomografía computada de tórax
Hallazgos: Árbol traqueo-bronquial principal permeable. No identifico focos de condensación ni nódulos. Enfisema centroacinar leve, de predominio en lóbulos superiores. No hay derrame pleural ni pericardico. Pequeños engrosamientos pleuroparenquimatosos biapicales, inespecíficos. Corazón de tamaño normal. Ateromatosis coronaria. Grandes vasos mediastínicos de calibre normal. Como variante anatómica, la arteria vertebral izquierda emerge directamente del arco aórtico. Ateromatosis aortica. No se observan linfonodos mediastínicos aumentados de tamaño. Esqueleto torácico sin lesiones de aspecto agresivo.
Impresión: Examen sin evidencia de diseminación torácica. Enfisema pulmonar. Ateromatosis aorto-coronaria.